Informe de TC de tórax
Hallazgos: Se compara con tomografía computada del año 2007. Arbol tráqueo bronquial principal permeable. Escasas imágenes de enfisema paraseptal en los lóbulos superiores sin cambios significativos. En el lóbulo inferior izquierdo se identifica dos pequeños nódulos de 3 y 2 mm. de diámetro aproximadamente ( sin cambios con respecto a tomografía computada previa). En el lóbulo inferior derecho se observa una pequeña densidad centrolobulillar ramificada que posiblemente representa impactación mucosa de la vía aérea pequeña. Calcificaciones parietales aórticas. Calcificaciones en arterias coronarias. Cámaras cardíacas de tamaño normal.
Impresión diagnóstica: Enfisema pulmonar sin cambios. Ateromatosis cálcica aórtica y coronaria. Pequeños nódulos pulmonares del lóbulo inferior izquierdo de naturaleza indeterminada sin cambios con respecto a control previo del año 2007. Pequeña densidad del lóbulo inferior derecho posiblemente de impactación mucosa de vía aérea pequeña.